INFORME DE TC DE TÓRAX

HALLAZGOS:
Examen técnicamente adecuado, con buena opacificación de la arteria pulmonar y sus ramas. No se observan defectos de llene en el árbol arterial pulmonar compatibles con trombos. Grandes vasos mediastínicos de trayecto y calibre conservado. Tronco de la arteria pulmonar de 30 mm de diámetro, con relación arteria pulmonar/ aorta menor de 1. Corazón de tamaño aumentado, con dilatación de ambas aurículas y relación VD/VI < 1. Calcificaciones en vasos coronarios izquierdos y en el plano valvular aórtico. Placas ateromatosas calcificadas en aorta y en vasos supraaórticos. No se observan linfonodos mediastínicos aumentados de tamaño. Leve derrame pleural bilateral, con densidad líquida. No se identifica derrame pericárdico significativo. Tráquea y bronquios principales permeables. Pequeño traqueocele el aspecto postero lateral derecho de la tráquea. No se identifican imágenes de condensación ni nódulos pulmonares sospechosos. Atelectasias subsegmentarias en lóbulo medio, língula y lóbulos inferiores. Engrosamiento septal de predominio basal asociado a opacidades en vidrio esmerilado en el aspecto posterior de ambos lóbulos inferiores, de aspecto congestivo. Esqueleto torácico sin lesiones de carácter agresivo. Extenso cambios edematosos del tejido celular subcutáneo y de las partes blandas de la pared toracoabdominal.

IMPRESIÓN:
Examen sin evidencia de tromboembolismo pulmonar. Signos de congestión pulmonar. Cardiomegalia. Leve derrame pleural bilateral. Ateromatosis aortocoronaria y de vasos supraaórticos.